Tomografía computada de tórax

Hallazgos:
Tráquea y bronquios principales permeables. Patrón de mosaico de perfusión en el lóbulo medio y en ambos lóbulos inferiores. No se observan focos de condensación ni nódulos pulmonares. No se observan adenopatías hiliares ni parietales. Linfonodos paracardiacos aumentados de tamaño. Corazón de tamaño normal, con escasa cantidad de líquido pericárdico. Grandes vasos mediastínicos de trayecto y calibre normales. Ateromatosis cálcica aorto-coronaria. No se observa derrame pleural ni neumotórax. Estructura ósea sin hallazgos relevantes que consignar.

Impresión:
Tenue patrón de mosaico del parénquima pulmonar, inespecífico. Leve cantidad de líquido pericárdico. Adenopatías paracardiacas. Ateromatosis cálcica aorto-coronaria.